INFORME DE TC DE TÓRAX

HALLAZGOS:
Árbol tráqueo bronquial permeable. Engrosamiento de las paredes bronquiales. Enfisema centro lobulillar leve a moderado que predomina en los dos tercios superiores de ambos pulmones. No se observa condensación. Opacidad lineal en vidrio esmerilado en el segmento posterior del lóbulo superior derecho. Atelectasias subsegmentaria basal posterior del lóbulo inferior. No se observa derrame pleural. Aortas ascendente dilatada de 42 mm de diámetro, y la descendente de 30 mm de diámetro. Tronco de la arteria pulmonar de 27 mm de diámetro, sin alteraciones. Corazón de tamaño normal. No se observa linfonodos mediastínicos aumentados de tamaño. Cálculo en vesícula biliar.

IMPRESIÓN DIAGNÓSTICA:
Enfisema centrolobulillar. Discreta dilatación de la aorta ascendente.